TOMOGRAFÍA COMPUTADA DE TÓRAX
ANTECEDENTES: Disnea en estudio de esfuerzos.
DESCRIPCIÓN DE HALLAZGOS: Tráquea y bronquios fuentes permeables. Engrosamiento difuso de las paredes bronquiales. Ocupación del bronquio lingular por una imagen alargada hipodensa con calcificaciones gruesas, que mide aproximadamente 40 mm de longitud y determina atelectasia distal parcial. Pequeños nodulillos periféricos y bandas parenquimatosas gruesas bibasales, inespecíficos. Trazas de enfisema centroacinar. Grandes vasos mediastínicos permeables y de calibre conservado, algunas placas de ateroma parcialmente calcificadas parietales en la aorta ascendente. Corazón de tamaño normal. No se observa derrame pericárdico. Calcificaciones en arterias coronarias Linfonodos normales. Pequeña hernia hiatal por deslizamiento. No se observa derrame pleural. Hernia diafragmática posterior izquierda con contenido adiposo. Secuelas de fracturas costales anteriores derechas.
IMPRESIÓN DIAGNÓSTICA: Lesión endobronquial lingular, de naturaleza indeterminada. Ateromatosis aórtica y coronaria. Hernia hiatal.